Tomografía computada de tórax

Hallazgos:
Aorta torácica permeable, de calibre y trayecto conservados en todos sus segmentos. No se identifican placas de ateroma, flap de disección, hematoma parietal ni segmentos estenóticos. Troncos supraaórticos permeables y de calibre normal. Tronco de la arteria pulmonar de calibre normal, mide 23 mm de diámetro. No se observan imágenes sugerentes de trombos en sus ramas principales. Corazón de tamaño normal, no se observa derrame pericárdico. Linfonodos mediastínicos de tamaño normal. Superficies pleurales sin alteraciones. Árbol traqueo-bronquial principal permeable. Pulmones adecuadamente insuflados, sin imágenes de condensación ni nódulos sospechosos. Esqueleto torácico sin lesiones traumáticas ni infiltrativas evidentes.

Impresión:
Estudio sin hallazgos de significado patológico.